Tomografía computada de tórax

Hallazgos:
Árbol tráqueo-bronquial principal permeable. Engrosamiento bronquial. Leve disminución de calibre de la tráquea superior, de aspecto secuelar, hasta 10 mm. Quiste aéreo de 16 mm en el lóbulo medio. No se observa imágenes de condensación. Nódulo de 5mm en el segmento basal posterior del LII (imagen 203). Otros nódulos de hasta 3 mm en el segmento medial del lóbulo medio (imagen 175 y 202) y en el pulmón izquierdo (imagen 97, 109, 163, 273). Atelectasia parcial de los segmentos basales del lóbulo inferior derecho. Moderado derrame pleural derecho, mayor que en examen previo. Se ha resuelto el derrame pleural izquierdo. Pleura sin alteraciones. Corazón de tamaño normal. Grandes vasos mediastínicos de trayecto y calibre normal. No se observa linfonodos mediastínicos aumentados de tamaño. Esqueleto óseo sin nuevas lesiones infiltrativas. Barras y tornillos de fijación en columna torácica T6 a T12 y cage intersomático, por resección de T9. Focos escleróticos en arcos costales sexto y séptimo a derecha, presentes en examen previo.

Impresión diagnóstica:
Nódulos pulmonares de etiología indeterminada. Derrame pleural derecho moderado, mayor que en TC previa, asociado a atelectasia parcial del lóbulo inferior derecho.